Hallazgos:
Las medidas de la aorta son las siguientes: SEGMENTO Medida (mm) Anillo valvular 22 Porción sinusal 43 Unión sinotubular 36 Aorta ascendente proximal 43 Aorta ascendente distal 38 Cayado aórtico 31 Istmo 36 Aorta descendente 28 Como variante de la normalidad se observa origen de la arteria carótida común izquierda en la porción proximal del tronco braquiocefálico derecho, el que presenta un calibre aumentado (25 mm). Arteria subclavia izquierda sin alteraciones. Múltiples placas calcificadas parietales aórticas, algunas de ellas ulceradas. Corazón de tamaño normal, sin derrame pleural. Calcificaciones de arterias coronarias. Grandes vasos mediastínicos de trayecto y calibre normal. Árbol tráqueo-bronquial principal permeable. Pulmones bien insuflados, sin focos de condensación. Bandas atelectásicas bibasales con algunas bronquiectasias por tracción en el lóbulo inferior izquierdo. Nódulo pulmonar de 3 mm paracisural izquierdo en el lobulo inferior izquierdo. No de observa derrame pleural. Linfonodos mediastínicos menores de 10 mm en ubicaciones pretraqueal, subcarinal y aortopulmonar. Escoliosis dorsolumbar con aplastamiento del aspecto anterior del 8º cuerpo vertebral dorsal.

Impresión:
Control de dilatación de la aorta ascendente y descendente proximal sin cambios significativos. Nódulo pulmonar posterior paracisural izquierdo de naturaleza indeterminada. Aplastamiento cuerpo vertebral D8 de aspecto osteoporótico.